TC de tórax

Hallazgos:
Examen técnicamente adecuado, con buena opacificación de la arteria pulmonar y sus ramas. No se observan defectos de llene en el árbol arterial pulmonar compatibles con trombos. Tronco de la arteria pulmonar de 27 mm de diámetro. Cámaras cardiacas de tamaño conservado, con relación VD/VI < 1. Dilatación de aorta ascendente con diámetro de hasta 41 mm. Resto de los Grandes vasos mediastínicos sin alteraciones. Ateromatosis calcificada aórtico-coronaria. No se observan linfonodos mediastínicos aumentados de tamaño. No se identifica derrame pleural. Pericardio sin alteraciones. Árbol traqueo-bronquial principal permeable. Pulmones con opacidades parcheadas en vidrio esmerilado y condensaciones, bilaterales con de predominio periférico y en los lóbulos inferiores con mayor compromiso del pulmón izquierdo, en este último compromete sus dos lóbulos. Asociada a leve engrosamiento septal liso. No se identifican nódulos pulmonares mayores de 5 mm de diámetro. Quiste pulmonar de 1 cm de diámetro en el segmento anterior del lóbulo superior izquierdo. Esqueleto torácico sin lesiones traumáticas ni destructivas.

Impresión:
Examen sin evidencias de tromboembolismo pulmonar. Neumonía multifocal con patrón altamente sugerentes de Covid-19. Aneurisma de la aorta ascendente. Ateromatosis calcificada aórtico-coronaria.